Hallazgos: Vía aérea principal permeable. Opacidades nodulares centrolobulillares en vidrio esmerilado en el segmento superior del LID, algunas con morfología de “árbol en brote” y pequeño foco de condensación lobulillar de 12 mm en el segmento superior del lóbulo inferior derecho (imagen 182) Nódulo peribronquiolar del segmento basal lateral del lóbulo inferior derecho, sin cambios (imagen 223). Atelectasias subsegmentarias basales izquierdas. No se observa derrame pleural ni pericárdico. Corazón de tamaño normal. Grandes vasos mediastínicos permeables, de calibre normal. El tronco de la arteria pulmonar mide 24 mm. No se observan linfonodos mediastínicos aumentado de tamaño. Lesiones escleróticas de aspecto no agresivo en el cuarto y noveno arcos costales izquierdos, sin cambios. Reservorio de quimioterapia en plano subcutáneo de región pectoral derecha, con extremo distal de su catéter en unión cavo-atrial.
Impresión: Signos de bronquiolitis infecciosa en el LID.